DESCRIPCIÓN DE HALLAZGOS:
Examen técnicamente adecuado, con buena opacificación de la arteria pulmonar y sus ramas. No se identifican defectos de llene en el árbol arterial pulmonar que sean compatibles con trombos. El tronco de la arteria pulmonar mide 20 mm. Cámaras cardíacas de tamaño conservado, con relación VD/VI <1. No se observa derrame pericárdico. Restantes grandes vasos mediastínicos de trayecto y calibre habitual. Adenopatías paratraqueales inferiores derechas de hasta 10 mm. Árbol traqueobronquial principal permeable, con escasas secreciones en su porción superior. Múltiples focos de condensación, asociados a opacidades en vidrio esmerilado que se distribuyen, predominantemente en la periferia, algunos con patrón peri lobulillar y que comprometen todos los lóbulos pulmonares, con mayor compromiso de ambos lóbulos inferiores. El compromiso del parénquima pulmonar es de aproximadamente un 30%. No se observa derrame pleural. Estructura ósea sin lesiones de aspecto agresivo.

IMPRESIÓN DIAGNÓSTICA:
Estudio sin evidencias de tromboembolismo pulmonar. Neumonía multifocal, con patrón típico para neumonía por COVID 19, con algunos signos que pudiesen sugerir organización. Adenopatías mediastínicas.